Descripción de hallazgos:
Árbol traqueo-bronquial principal permeable. Atelectasias subsegmentarias bibasales. No se observan imágenes de condensación ni nódulos mayores de 4 mm. de aspecto sospechoso. No se observa derrame pleural. Corazón de tamaño normal. Pericardio sin alteraciones. Grandes vasos mediastínicos sin alteraciones. Se observa ductus arterioso persistente, fino conectando aorta descendente con la rama izquierda de arteria pulmonar. No se observan adenopatías mediastínicas. Esqueleto torácico sin evidencias de lesiones óseas traumáticas ni destructivas. Espondilosis dorsal multisegmentaria. Tiroides impresiona aumentada de tamaño, identificándose nódulos bilaterales, el mayor a derecha mide 20 mm, puede ser caracterizado de mejor manera con ultarsonido.

Impresión diagnóstica:
Bocio nodular persistente, permeable